INFORME DE TC DE TÓRAX

HALLAZGOS:
Adecuada opacificación del tronco de la arteria pulmonar y sus ramas, sin observar defectos de llenado sugerentes de tromboembolismo en ramas principales, segmentarias y subsegmentarias. Aorta, vena cava superior y ramas supraaórticas permeables, de calibre normal. La aorta ascendente mide 29 mm, la descendente 25 mm. La arteria pulmonar principal mide 25 mm Linfonodos mediastínicos normales. Corazón de tamaño normal. No hay derrame pericárdico. Tráquea y vía aérea principal permeable. Pequeño divertículo traqueal de 11 mm en le aspecto postero lateral derecho de la traquea, sobre el cayado aórtico. No se observan focos de condensación pulmonar. No hay signos de derrame pleural o neumotórax. Leves fenómenos hipoventilatorios en ambos lóbulos inferiores.

IMPRESIÓN DIAGNÓSTICA:
Examen sin evidencias de tromboembolismo pulmonar.